Hallazgos: Examen limitado por artefacto de movimiento respiratorio. Vía aérea principal permeable, con discreto engrosamiento bilateral de las paredes bronquiales. No se observa focos de condensación ni nódulos pulmonares sospechosos. Enfisema centro lobulillar bilateral de predominio en lóbulos superiores moderado. No se observa derrame pleural. Grandes vasos mediastínicos permeables y de calibre conservado. Corazón de tamaño conservado. Calcificaciones en el plano valvular aórtico, en la pared de la aorta y en troncos supraaórticos. Linfonodos mediastínicos de tamaño normal. Esqueleto torácico sin lesiones de tipo destructivo.
Impresión: Enfisema pulmonar. Ateromatosis aórtica y de troncos supraaórticos.